TC de tórax
Descripción de hallazgos: Vía aérea principal permeable. No se observa imágenes de condensación ni nódulos sospechosos. Nódulo intracisural derecho de 4 mm (imagen 174), compatible con linfonodo. No se observa derrame pleural. Pequeñas placa pleural calcificada en el aspecto anterior del tercio medio derecho. Corazón de tamaño normal. No se identifica derrame pericárdico. Grandes vasos mediastínicos de calibre normal, permeables. Ateromatosis aórtica. No se observan linfonodos aumentados de tamaño. Esqueleto torácico sin lesiones destructivas. Pequeño foco de enostosis en el 2° arco costal derecho. Como variante anatómica se identifica articulación entre los aspectos posteriores de los 5° y 6° arcos costales derechos. Leve dilatación esofágica, con contenido hidroaéreo.
Impresión diagnóstica: Dilatación esofágica. Ateromatosis aórtica.